Hallazgos: Árbol traqueo-bronquial principal permeable. No se identifican imágenes de condensación ni nódulos. Fenómenos hipoventilatorios de ambas bases pulmonares No se observa derrame pleura ni neumotórax. No se identifica derrame pericárdico. Corazón de tamaño normal. Grandes vasos mediastínicos de trayecto y calibre normales. Adenopatías paratraqueales, subcarinales e hiliares de hasta 10 mm, algunas parcialmente calcificadas. Irregularidad en la cortical del arco costal anterior de la 5° costilla derecha. Colecistolitiasis.
Impresión diagnóstica: Adenopatías mediastínicas inespecíficas. Colecistolitiasis.